TC de tórax

Hallazgos:
Examen técnicamente adecuado, con buena opacificación de la arteria pulmonar y sus ramas. No se observan defectos de llene en el árbol arterial pulmonar compatibles con trombos. Tronco de la arteria pulmonar de 32 mm de diámetro. Leve cardiomegalia, cámaras cardiacas con relación VD/VI < 1. Pericardio sin alteraciones. Grandes vasos mediastínicos sin alteraciones. No se observan linfonodos mediastínicos aumentados de tamaño. Leve derrame pleural bilateral. Árbol traqueo-bronquial principal permeable. Pulmones sin imágenes de condensación ni nódulos sospechosos. Esqueleto torácico sin lesiones. Alambres de esternotomía continuos. Enfisema de partes blandas y neumoperitoneo, pueden estar en contexto de cambios postquirúrgicos, correlacionar con antecedentes y controlar.

Impresión diagnóstica:
Examen sin evidencias de tromboembolismo pulmonar. Signos de hipertensión pulmonar. Leve cardiomegalia. Leve derrame pleural bilateral.